TC de tórax
Hallazgos: Árbol tráqueo bronquial permeable. Focos de relleno alveolar de predominio subpleural, en ambos lóbulos superiores, lóbulo medio y segmentos superiores de los lóbulos inferiores. Algunos de estos focos tienen distribución peri broncovascular y otros periféricos. Enfisema centrolobulillar de predominio apical. Nódulo sólido poligonal pulmonar basal lateral derecho de 5 mm. Nódulo de 4 mm en el LII. Otros pequeños nódulos sólidos ovalados menores de 4 mm. No se observa derrame pleural ni neumotórax. No se observan linfonodos mediastínicos aumentados de tamaño. Algunos linfonodos supraclaviculares de predominio derecho menores de 10 mm. Linfonodos axilares bilaterales de morfología conservada. Grandes vasos mediastínicos de calibre normal, la aorta ascendente mide 28 mm y el tronco de la arteria pulmonar 17 mm. Ateromatosis cálcica aórtica. Corazón de tamaño normal. No se observa derrame pericárdico. Al menos 4 lesiones hipodensas hepáticas, bien delimitadas, con atenuación menor de 10 UH, compatibles con quistes hepáticos. Clips quirúrgicos de colecistectomía. Leve dilatación de la vía biliar intra hepática, mide 8 mm.
Impresión diagnóstica: Imágenes de relleno alveolar lobulillar bilateral, que pueden estar en contexto inflamatorio - infeccioso. Se sugiere controlar. Enfisema pulmonar. Nódulos pulmonares de naturaleza indeterminada. Ateromatosis cálcica aórtica.